INFORME DE TC DE TÓRAX
DESCRIPCIÓN DE HALLAZGOS: Tráquea y bronquios principales permeables. Pulmones bien insuflados, presentan enfisema leve de predominio en lóbulos superiores. Nódulo triangular de en la cisura izquierda, de 6 mm (imagen 173) y otra la cisura derecha de 4 mm (imagen 200) con características de linfonodos típicos. Nódulo de 3 mm en lóbulo superior derecho (imagen 83). Tenues opacidades centrolobulillares en vidrio esmerilado en ambos lóbulos superiores compatibles con bronquiolitis respiratoria. Corazón y vasos mediastino de calibre y trayecto conservados, no hay adenopatías mediastínicas. Pericardio fino y sin derrame, superficies pleurales sin alteraciones. No se demostró lesiones óseas. En la imagen de abdomen superior se ve un nódulo de 2 cm en glándula suprarrenal derecha con densidad de 2 UA, compatible con adenoma.
IMPRESIÓN: Enfisema leve y signos de bronquiolitis respiratoria, entidades vinculadas al hábito tabáquico. Pequeño nódulo pulmonar de aspecto indeterminado se sugiere controlar. Adenoma suprarrenal derecho.